Hallazgos: Árbol traqueo-bronquial principal permeable. Parénquima pulmonar muestra atenuación inhomogénea en mosaico, lo que se exacerba en la adquisición de espiración, consistente con atrapamiento aéreo. No se observan focos de condensación ni nódulos pulmonares sospechosos. Superficies pleurales y pericardio sin alteraciones. Corazón de tamaño normal. Grandes vasos mediastínicos de calibre y trayecto conservado. Escasas placas calcificadas parietales del arco aórtico. No se observan adenopatías mediastínicas. Cambios degenerativos en columna dorsolumbar. No se observan lesiones óseas infiltrativas evidentes.
Impresión: Significativo atrapamiento aéreo, que impresionan en el contexto de patología obstructiva de la vía aérea pequeña.